Tomografía computada de tórax

Descripción de hallazgos:
Árbol tráqueo-bronquial principal permeable, de calibre conservado. En particular, no se observa lesión en bronquio del lóbulo medio y segmentarios. Discreto aumento de grosor de las paredes bronquiales. Densidades irregulares gruesas en ambos ápices pulmonares, de aspecto cicatricial. Pequeños nódulos pulmonares solidos menores de 4 mm en el lóbulo superior derecho, de distribución periférica. Grandes vasos mediastínicos de calibre normal. Calcificaciones parietales aorticas. No se observa derrame pleural. No se observa linfonodos aumentados de tamaño. Corazón de tamaño normal.

Impresión diagnóstica:
Pequeños nódulos pulmonares de naturaleza indeterminada. No se observa lesión en lóbulo medio. Aumento de grosor de paredes bronquiales, lo que puede guardar relación con hábito tabáquico.